HALLAZGOS: Tráquea y bronquios principales permeables. Nódulos sólidos de contorno liso de distintos tamaños, hasta 19 mm de diámetro en el segmento posterior del lóbulo superior derecho, localizados de forma aleatoria en todos los lóbulos pulmonares, algunos lobulados. No se observan focos de condensación. No se identifica derrame pleural ni pericárdico. Corazón de tamaño normal. Grandes vasos mediastínicos permeables y de calibre conservado. Múltiples adenopatías cervical inferior derecha, retrotraqueales, paratraqueales superiores e inferiores derechas, subcarinales, subcaórticas, paraaórticas, hiliares bilaterales, paraesofágicas y retrocrurales, de hasta 22 mm de diámetro en el grupo subcarinal. No se observan lesiones óseas traumáticas ni destructivas.
IMPRESIÓN DIAGNÓSTICA: Nódulos pulmonares bilaterales y adenopatías hiliares y mediastínicas, compatibles con implantes secundarios.